Tomografía computada de tórax

Hallazgos:
Examen técnicamente adecuado, con opacificación apropiada de la arteria pulmonar y sus ramas. No se observa defectos de llenado en la circulación arterial pulmonar compatibles con trombos. Tronco de la arteria pulmonar de 27 mm de diámetro. Cámaras cardiacas de tamaño conservado, con relación VD/VI < 1. Aorta y vena cava superior de calibre normal. Ateromatosis aórtica, coronaria y de troncos supra-aórticos. Árbol traqueo-bronquial principal permeable. Traqueocele posterolateral derecho sin cambios. Leve engrosamiento parietal bronquial difuso. Han aparecido varios nódulos pulmonares, de distribución aleatoria, sólidos y subsólidos, el mayor de ellos ubicado en el segmento superior del lóbulo inferior derecho, de 8 mm de diamétro (imagen 129). Persiste pequeño nódulo en vidrio esmerilado ubicado en el segmento ápico - posterior del lóbulo superior izquierdo (imagen 70), sin variaciones significativas. Opacidades lineales subpleurales en el lóbulo inferior derecho. No se observa focos de condensación. Enfisema paraseptal leve, sin cambios. Superficies pleurales y pericardio sin alteraciones. Adenopatías subcarinal de 16 mm de diámetro y paraesofágicas inferiores derechas de hasta 15 mm. Linfonodo retrocrural derecho y algunos linfonodos hiliares derechos de 7 mm . Ha aparecido un conglomerado de adenopatías axilares y supraclaviculares izquierdas, que mide aproximadamente 18 x 8 cm, de densidad homogénea. Esqueleto torácico sin lesiones de aspecto agresivo. Adenopatías en hilio hepático y peripancreraticas. Bazo presenta aumento de tamaño.

Impresión diagnóstica:
Examen sin evidencias de tromboembolismo pulmonar. Aparición de nódulos pulmonares bilaterales, adenopatías mediastínicas, abdominales, y conglomerados adenopáticos axilares y supraclaviculares izquierdos, probablemente secundarios a proceso linfoproliferativo. Esplenomegalia. Resto del estudio sin cambios.